Informe de TC de tórax

Hallazgos:
Vía aérea principal permeable. No se observa imágenes de condensación. Persisten numerosos nódulos pulmonares bilaterales, sin cambios significativos respecto a examen previo. Focos de fibrosis cortical en el lóbulo superior derecho y lóbulo medio de aspecto post actínico. Suturas metálicas en el lóbulo medio. No se observa derrame pleural ni neumotórax. Tronco de la arteria pulmonar aumentado de calibre hasta 41 mm. Aorta torácica permeable y de calibre normal. Corazón de tamaño normal. Linfonodos mediastínicos levemente aumentados de tamaño. Fracturas costales antiguas de arcos posteriores derechos.

Impresión:
Nódulos pulmonares bilaterales de naturaleza indeterminada, estables en tamaño y número. Cambios fibrosos en lóbulo superior derecho y lóbulo medio de aspecto post actínico. Aumento de calibre de la arteria pulmonar. Fracturas costales antiguas derechas.